TC de tórax

Hallazgos:
Árbol tráqueo-bronquial principal permeable. Placas ateromatosas calcificadas en las paredes aorticas y ramas supraaórticas. Tronco arterial braquiocefalico derecho tortuoso. Nodulo de 3,5 mm en el segmento anterior del lóbulo superior izquierdo. Pequeño quiste pulmonar con contenido aéreo, de 14 mm en el lobulo inferior derecho. No se observa derrame pleural. No se observa linfonodos mediastínicos aumentados de tamaño. Corazón de tamaño normal.

Impresión diagnóstica:
Pequeño nódulo pulmonar de naturaleza indeterminada. Ateromatosis calcica aortica.